DESCRIPCIÓN DE HALLAZGOS:
Vía aérea principal permeable. No se observa focos de condensación. Pequeño nódulo pulmonar calcificado en el segmento basal posterior de lóbulo inferior izquierdo, benigno. No se observa nódulos pulmonares sospechosos ni derrame pleural. Grandes vasos mediastínicos permeables y de calibre conservado. Corazón de tamaño normal. Linfonodos mediastínicos de tamaño y morfología normales. Esqueleto torácico sin lesiones destructivas.

IMPRESIÓN:
Sin evidencia de diseminación secundaria.